Tomografía computada de tórax
Antecedentes : TU apéndice en control. Se dispone de PET CT previo del 4 de enero de 2016 para comparar. Hallazgos. Tráquea y bronquios de calibre normal, permeable. No se han agregado lesiones nodulares pulmonares. Banda atelectásica en língula, sin cambios. No se visualiza derrame pleural. Corazón de tamaño normal. Arteria pulmonar de calibre conservado. Aorta de calibre y normal, con placas de ateroma parcialmente calcificada las paredes. Tronco vasculares supraaórticos de calibre normal, permeables. Origen de arteria vertebral izquierda desde cayado aórtico. No se identifican adenopatías en mediastino. No se han agregado lesiones óseas destructivas.
Impresión diagnóstica: Examen sin evidencias de diseminación al tórax por su enfermedad de base. No hay variaciones significativas respecto del control previo.